Descripción de hallazgos:
Pequeños divertículos traqueales y del bronquio principal izquierdo. Impactación mucosa a nivel de bronquios subsegmentarios derechos. Leve enfisema de predominio centrolobulillar y algunas bulas, la mayor de 23 mm en la língula. Áreas en vidrio esmerilado en los segmentos basales posteriores mayores a derecha, tenues opacidades en vidrio esmerilado centrolobulillares bilaterales. Bandas atelectásicas bibasales. Pequeños nódulos calcificados de aspecto benigno en ambos pulmones. No se observa derrame pleural ni neumotórax. Corazón de tamaño normal, pericardio sin alteraciones. Vasos mediastínicos de trayecto y calibre normal. El tronco de la arteria pulmonar mide 24 mm. Ateromatosis calcificada del arco aórtico. Esófago sin alteraciones. No se observan linfonodos mediastínicos aumentados de tamaño. Discreta espondilosis dorsal. No se observan lesiones óseas agresivas.

Impresión:
Enfisema leve, de predominio centrolobulillar. La opacidades centrolobulillares y basales en vidrio esmerilado puede representar un proceso inflamatorio - Infeccioso o bien manifestar bronquiolitis celular. Ateromatosis calcificada del arco aórtico.